Hallazgos: Extenso enfisema subcutáneo en cuello, pared toraco-abdominal de predominio anterior y enfisema mediastínico. Tubo endotraqueal con extremo en la región proximal del bronquio fuente derecho. Irregularidad y aparente solución de continuidad de la pared posterior de la traquea que nace aproximadamente a 5.5 cm del cartílago cricoides y se extiende por 2.6 cm. Focos de condensación bilaterales en las regiones perihiliares en los lóbulos inferiores. No se observa derrame pleural ni neumotórax. Grandes vasos mediastínicos de trayecto y calibre conservados. Corazón aumentado de tamaño. No se observan linfonodos mediastínicos aumentados de tamaño. Catéter subclavio izquierdo con extremo en vena cava superior. Sonda enteral avanzada al abdomen.
Impresión: Hallazgos compatibles con ruptura traqueal posterior. Extenso enfisema subcutáneo cervical, de pared toraco-abdominal y mediastínico. Intubación monobronquial derecha. Focos de condensación multifocales. Cardiomegalia.